Informe de TC de tórax
Hallazgos: Árbol traqueo bronquial principal permeable. No se observa focos de condensación ni nódulos pulmonares sospechosos. Pequeño nódulo de 2 mm calcificado en el segmento lingular inferior, benigno (imagen 196). Superficie pleural sin alteraciones. Corazón de tamaño normal. No se observa derrame pericárdico. Grandes vasos mediastínicos de calibre y trayecto normales. No se observa linfonodos mediastínicos aumentados de tamaño. Esqueleto torácico sin lesiones infiltrativas ni traumáticas evidentes.
Impresión: Examen sin hallazgos de significado patológico.